TOMOGRAFÍA COMPUTADA DE TÓRAX

HALLAZGOS:
Vía aérea central principal permeable. No identifico focos de condensación. Múltiples nódulos pulmonares bilaterales de distribución aleatoria, algunos de contornos lobulados y centro hipodenso, los de mayor tamaño en segmentos superior y basal posterior del lóbulo inferior derecho, que miden 13 y 14 mm respectivamente. Los de mayor tamaño en pulmón izquierdo se ubican en el lóbulo inferior y miden aproximadamente entre 8 y 10 mm. Enfisema pulmonar centroacinar confluente hacia las regiones apicales y paraseptal leve. Retículo periférico subpleural bilateral con leve predominio en lóbulos inferiores asociado a vidrio esmerilado y algunas pequeñas bronquiectasias y bronquiolectasias por tracción hacia las bases pulmonares. No se observa panalización. Tronco de la arteria pulmonar de 32 mm. Aorta de calibre conservado, con numerosas calcificaciones parietales en el arco y en aorta descendente Los troncos vasculares supraaórticos también muestran placas ateromatosas calcificadas. Corazón de tamaño normal. Extensas calcificaciones en vasos coronarios. Pericardio fino, sin derrame. No se observa derrame pleural. Adenopatía hiliar derecha de 11 mm. Resto de los linfonodos mediastínicos e hiliares menores de 10 mm. Esqueleto torácico sin lesiones de aspecto agresivo evidentes. Hundimiento y fractura de la plataforma superior del cuerpo vertebral de T12. Leve dilatación del esófago torácico y pequeña hernia hiatal por deslizamiento.

IMPRESIÓN DIAGNÓSTICA:
Múltiples nódulos pulmonares bilaterales de aspecto metastásico. Adenopatía hiliar derecha. Leve a moderado enfisema pulmonar. Signos de enfermedad pulmonar intersticial difusa, con elementos incipientes de fibrosis. Ateromatosis de vasos coronarios, aórtica y de troncos supraaórticos. Leve dilatación del tronco de la arteria pulmonar. Pequeña hernia hiatal.